Tomografía computada de tórax

Hallazgos:
Vía aérea principal permeable. No se observa focos de condensación ni derrame pleural. Persiste nódulo de 5 mm en el segmento anterior del lóbulo superior derecho (imagen 55) y las pequeñas densidades nodulares de hasta 4 mm en segmento basal lateral de lóbulo inferior izquierdo (imagen 114), sin cambios significativos. No han aparecido nuevos nódulos. Grandes vasos del mediastino de trayecto conservado. El tronco de la arteria pulmonar mide 31 mm. Corazón de tamaño normal. Linfonodos mediastínicos de tamaño normal. Esqueleto torácico sin lesiones destructivas. Leve ascenso diafragmático derecho.

Impresión diagnóstica:
Pequeños nódulos pulmonares estables en tamaño. Aumento de calibre del tronco de la arteria pulmonar.